TC de tórax
Hallazgos: Adecuado contraste de la arteria pulmonar y ramas principales. No se observa defectos de llene sugerente de trombos. Tronco de la arteria pulmonar de calibre normal, mide 27 mm. Aumento de calibre de la aorta ascendente hasta 40 mm. Dilatación sacular focal de la pared lateral del arco aórtico de aproximadamente 16 x 6 mm. Placas de ateroma mixtas parietales aórticas y en troncos supraaórticos. Corazón levemente aumentado de tamaño, con crecimiento del ventrículo derecho. Linfonodos mediastínicos de tamaño normal. Vía aérea principal permeable. Pequeña área periférica de relleno alveolar y fenómenos atelectásicos en el lóbulo inferior derecho. Derrame pleural laminar bilateral. No se observa neumotórax. Hernias diafragmáticas posteriores bilaterales con contenido adiposo. Hernia paramediana derecha en la pared abdominal, con contenido adiposo y asas intestinales. Imágenes quísticas renales izquierdas de hasta 86 mm. Aneurisma de la aorta abdominal infrarrenal con prótesis endovascular. Leve aerobilia.
Impresión diagnóstica: Examen sin evidencias de tromboembolismo pulmonar. Dilatación de aorta ascendente y dilatación sacular del arco aórtico. Ateromatosis cálcica aórtica y de troncos supraaórticos. Derrame pleural laminar bilateral. Aneurisma de aorta abdominal.